TC de tórax
Hallazgos: Árbol traqueo-bronquial principal permeable. Regresión del derrame pleural. No se observan focos de condensación ni nódulos sospechosos. Corazón de tamaño normal. No se identifica derrame pericárdico en este control. Grandes vasos arteriales de trayecto y calibre normales. El tronco de la arteria pulmonar mide 25mm. Significativa disminución de tamaño de masa mediastínica anterior que rodea las estructuras vasculares. Persisten signos de obstrucción venosa en el tronco braquiocefálico derecho y en parte de la vena subclavia con reflujo a la vena yugular, circulación colateral y paso filiforme de contraste en el tronco. La vena cava superior y el tronco braquiocefálico izquierdo se observan de calibre normal. No se identifican lesiones óseas destructivas.
Impresión: Significativa disminución de tamaño de masa mediastínica anterior. Obstrucción crónica del tronco braquiocefálico derecho. Regresión del derrame pleural bilateral.